INFORME DE TC DE TÓRAX

HALLAZGOS:
Árbol traqueobronquial principal permeable. Ha aparecido una lesión sólida de 14 mm (imagen 152), homogénea y de contornos bien delimitados en estrecho contacto con bronquios de segmentos anteriores basales del LID. No se observan focos de condensación. Enfisema paraseptal substancia bilateral y trazas de enfisema centilobular, sin cambios. Sin derrame pleural. Grandes vasos mediastínicos de trayecto y calibre habitual. Ateromatosis cálcica de arteria subclavia izquierda, que determina estenosis aproximadamente un 50%. Corazón de tamaño normal. Contorno nodular de la pared lateral apical en el VI que puede corresponder a una lesión miocárdica. Han aparecido lesiones nodulares en el tejido graso extrapleural a nivel del tercer y cuarto espacio intercostal derecho (imágenes 92 y 109), la de mayor tamaño mide 8 mm. Han aparecido también masas intercostales derechas que se extienden al tejido adiposo extrapleural a nivel del séptimo y octavo espacio intercostal (imágenes 194, 201 y 203), que miden 20, 22 y 45 milímetros en su eje mayor axial respectivamente. La lesión retrocrural derecha ha aumentado de tamaño, actualmente mide 27 mm, sin invadir la vértebra adyacente. No han aparecido lesiones óseas de aspecto agresivo.

IMPRESIÓN:
Aparición de nódulos sólidos extrapleurales derechos y nódulo pulmonar, que impresionan corresponder a plasmocitomas. Leve aumento de tamaño de la lesión retrocrural derecha. Posible lesión nodular en la pared del VI. Resto del estudio sin cambios.